Descripción de hallazgos:
Arbol traqueo-bronquial principal permeable. Pulmones adecuadamente insuflados. Se observan numerosas opacidades centrolobulillares bilaterales, de predominio derecho, la mayoría con configuración en árbol en brote, difusas, con mayor dominancia en lóbulos medio, lingular y segmentos basales bilaterales. Se observa en el aspecto superior del segmento medial del lóbulo medio y en el segmento basal ántero-medial del lóbulo inferior izquierdo áreas de patrón reticular interlobulillar e intralobulillar, condensación asociado a algunas bronquiectasias y bronquioloectasias por tracción. Nódulo de aspecto sólido de 9 mm en el segmento posterior del lóbulo superior derecho. Nódulo calcificado del segmento basal posterior del lóbulo inferior izquierdo. Quiste enfisematoso pulmonar del segmento ántero-medial del lóbulo inferior izquierdo que mide 18 mm de diámetro máximo y un segundo quiste en el segmento basal posterior del lóbulo inferior derecho de 10 mm. Leve engrosamiento de la superficie pleural de ambos ápices, de aspecto cicatricial. Pericardio sin alteraciones. Corazón de tamaño normal. Se observan adenopatías subcarinales, ventana aortopulmonar e hiliares derechas que miden hasta 13 mm de diámetro menor. Grandes vasos mediastínicos de trayecto y calibre normales, el tronco de la arteria pulmonar mide 28 mm. Esqueleto torácico no muestra lesiones de aspecto agresivo. Nódulo tiroideo derecho de 7 mm.

Impresión:
Los hallazgos descritos en el parénquima pulmonar son compatibles con una bronquiolitis infecciosa. En el diagnóstico diferencial etiológico se sugiere considerar una enfermedad micobacteriana. Nódulo pulmonar del segmento posterior del lóbulo superior derecho de naturaleza indeterminada.